TC de tórax

Hallazgos:
Adecuada opacificación de la arteria pulmonar y sus ramas. No se reconocen defectos de llene en el árbol arterial pulmonar. Tronco de la arteria pulmonar de 26 mm de diámetro. Corazón de tamaño conservado, con relación VD/VI menor a 1. Pericardio sin alteraciones. Mínimas placas de ateroma calcificadas en el arco y en la aorta descendente y en arteria subclavia derecha. Superficies pleurales sin alteraciones. Linfonodo paratraqueal inferior derecho calcificado. No se identifican adenopatías mediastínicas. No se observan focos de condensación ni nódulos sospechosos mayores de 5 mm. Pequeñas bandas atelectásicas bibasales. Esqueleto torácico sin lesiones óseas traumáticas ni destructivas. Cambios degenerativos en la columna dorsal. Leve enfisema en el plano muscular de la pared toracoabdominal anterolateral derecha.

Impresión diagnóstica:
Examen sin evidencia de tromboembolismo pulmonar. Ateromatosis leve de la aorta torácica y vasos supraaórticos. Enfisema de la pared toracoabdominal derecha.